TC DE TÓRAX

DESCRIPCIÓN DE HALLAZGOS:
Árbol traqueobronquial principal permeables. Bronquiectasias quísticas y varicosas centrales, ubicadas predominantemente en el segmento apical del LID, anterior y posterior del LSD y anterior del LSI, de leve mayor tamaño y extensión que en el estudio previo. Impactaciones mucosas hiperdensas de la vía aérea asociadas a pequeños nódulos centrolobulillares, algunos de morfología en árbol en brote de predominio en ambos lóbulos superiores. No observo focos de condensación. Dos opacidades en vidrio esmerilado en el segmento ápico-posterior del LSI No observo derrame pleural ni neumotórax. Corazón de tamaño normal. Pericardio sin alteraciones. Aorta torácica de calibre y trayecto conservados en todos sus segmentos. Arterias bronquiales con origen en el arco aórtico, menores de 2 mm de diámetro. El tronco de la arteria pulmonar mide 20 mm de diámetro. No se observan adenopatías mediastínicas.

IMPRESIÓN DIAGNÓSTICA:
Hallazgos compatibles con aspergilosis broncopulmonar alérgica (ABPA), con leve mayor compromiso parenquimatoso que en estudio previo. Focos de vidrio esmerilado pueden estar en contexto de hemorragia pulmonar.